DESCRIPCIÓN DE HALLAZGOS: Árbol tráqueo-bronquial principal permeable. Engrosamiento bronquial. Imágenes de reticulo intralobulillar en lóbulo superior izquierdo, lóbulo medio y lóbulos inferiores de distribución periférica, sin un claro gradiente ápico - basal, asociado a algunas bronquiectasias y bronquiolectasias por tracción de predominio en lóbulos inferiores, con algunas impactaciones mucosas distales, hallazgos que no han variado significativamente respecto a examen previo. No se observa panalización. Leve enfisema pulmonar paraseptal en lóbulos superiores. No se observa imágenes de condensación. Nódulos sólidos de 6 mm en el segmento ápico-posterior del LSI (im 60) y de 9 mm en el segmento basal lateral del LID (im 113), sin cambios. Superficies pleurales y pericardio sin alteraciones. No se observa derrame pleural. Aorta y arteria pulmonar de calibre conservado. Ateromatosis cálcica aórtica y de vasos supra aórticos. Corazón de tamaño normal. Calcificaciones coronarias. No se observa adenopatías hiliares ni mediastínicas. Esqueleto torácico sin lesiones infiltrativas. Pequeña hernia diafragmática posterior izquierda con contenido adiposo. Algunos signos de daño hepático crónico. Lesión quística hepática derecha. Prominencia de vasos periesplénicos. Pequeña hernia hiatal por deslizamiento.
IMPRESIÓN: Enfermedad pulmonar fibrosante, con patrón inconsistente con UIP, estable respecto a examen previo. Leve enfisema pulmonar. Nódulos pulmonares estables, de origen indeterminado. Ateromatosis aórtica, de vasos supra aórticos y coronaria. Signos de daño hepático crónico. Quiste hepático derecho. Pequeña hernia hiatal.